Descripción de hallazgos: Árbol traqueo-bronquial principal permeable. Parénquima pulmonar de volumen conservados, No se identifican imágenes de condensación, ni nódulos. Bulla subpleural de 10 mm en vértice derecho, y de 5 mm en vértice izquierdo. Neumotórax derecho laminar, apical y basal. Tubo de drenaje pleural en hemitórax derecho. Superficies pleurales y pericardio sin alteraciones. Corazón de tamaño normal. Grandes vasos mediastínicos de trayecto y calibre normales. No se observan linfonodos mediastínicos aumentados de tamaño. Esqueleto torácico sin lesiones traumáticas ni infiltrativas evidentes. Cisura accesoria medial del lóbulo superior derecho.
Impresión diagnóstica: Bullas apicales bilaterales. Mínimo neumotórax derecho.